TC de tórax

Hallazgos:
Examen limitado técnicamente por artefactos de movimiento. Árbol traqueo-bronquial principal permeable. Pulmones hipoinsuflados, con imágenes reticulares bibasales. No se observa focos de condensación neumotorax ni derrame pleural. Superficies pericardio sin alteraciones. No se observan defectos de llene en el árbol arterial pulmonar compatibles con trombos. Tronco de la arteria pulmonar de 24 mm de diámetro. Grandes vasos mediastínicos sin alteraciones. No se observan linfonodos mediastínicos aumentados de tamaño Corazón de tamaño normal. Grandes vasos mediastínicos de trayecto y calibre normales. No se observan linfonodos mediastínicos aumentados de tamaño. Esqueleto torácico sin lesiones traumáticas evidentes. Espondiilosis dorsal incipiente

Impresión:
Examen sin evidencias de una lesión traumática torácica actual. Espondilosis dorsal incipiente.